Tomografía computada de tórax
Hallazgos: Examen con buena opacificación de la arteria pulmonar hasta ramas segmentarias proximales. No se observan defectos de llene en el árbol arterial pulmonar que sugieran trombos. Tronco de la arteria pulmonar de 38 mm de diámetro. Resto de los grandes vasos mediastínicos sin alteraciones. Dilatación del ventrículo izquierdo. Adecuada relación VD/VI < 1. No identifico derrame pericárdico. No se observan adenopatías mediastínicas. Derrame pleural bilateral de moderada cuantía a izquierda y de leve cuantía a derecha. Sin signos de loculación. Árbol traqueo-bronquial principal permeable. Pulmones poco insuflados, sin imágenes de condensación ni nódulos sospechosos. Atelectasia parcial de los segmentos basales a izquierda. Esqueleto torácico sin lesiones.
Impresión: Examen sin evidencias de tromboembolismo pulmonar. Dilatación del tronco arteria pulmonar, que podría estar en contexto de hipertensión pulmonar. Dilatación del ventriculo izquierdo. Derrame pleural bilateral, de moderada cuantía a izquierda y de leve cuantía a derecha. Atelectasia parcial de segmentos basales izquierdos.